HALLAZGOS:
Árbol traqueo-bronquial principal permeable. Persisten condensaciones en ambos lóbulos inferiores, lóbulo superior derecho y lóbulo medio sin cambios significativos. También persisten los signos de compromiso inflamatorio en la vía aérea distal. Ha aparecido un pequeño foco de relleno alveolar asociado a opacidad en vidrio esmerilado en el segmento lingular. Ha aumentado levemente el derrame pleural de forma bilateral, sin signos de loculación. Ha aparecido leve derrame pericárdico. Atelectasias bibasales sin cambios significativos. Catéter venoso central izquierdo con extremo distal en aurícula derecha. Lesión hipodensa en cuerpo vertebral lumbar que estaba presente previamente y sin cambios. Resto del examen sin cambios significativos.

IMPRESIÓN:
Aumento leve del derrame pleural bilateral. Leve derrame pericárdico. Focos de condensación sin variaciones significativas. Resto sin cambios.